Tomografía computada de tórax

Hallazgos:
Vía aérea principal permeable. Escasas imágenes de enfisema. Bronquiectasia aislada apical en el lóbulo superior derecho. No se identifican imágenes de condensación ni nódulos sospechosos. Corazón de tamaño normal. Grandes vasos del mediastino de calibre normal. No se identifican adenopatías mediastínicas. Espondilosis y discopatía degenerativa multisegmentaria. No se identifican lesiones óseas destructivas.

Impresión:
Sin evidencias de diseminación torácica.